TC DE TÓRAX
HALLAZGOS: Árbol traqueo bronquial principal de calibre conservado y permeable. Enfisema centrolobulillar bilateral de predominio en lóbulos superiores. No se identifican imágenes de condensación. No hay signos de derrame pleural ni neumotórax. Aorta torácica, arteria pulmonar y grandes troncos arteriales supraaórticos de calibre normal y permeables. Corazón de tamaño normal, sin derrame pericárdico. Calcificaciones en arteria coronaria izquierda. No se identifican linfoadenopatías mediastínicas.
IMPRESIÓN DIAGNÓSTICA: Enfisema centrolobulillar. Ateromatosis cálcica coronaria.